Tomografía computada de tórax

Hallazgos:
Artefacto por movimiento cardíaco y respiratorio. Adecuado contraste de la arteria pulmonar y sus ramas principales, sin identificarse defectos de llene sugerentes de trombos. El tronco arteria pulmonar de calibre normal, mide 25 mm. Corazón de tamaño normal, con una relación VD/VI menor de 1. No se observa derrame pericárdico. Aorta torácica permeable de calibre conservado. Linfonodos cervicales inferiores y mediastínicos paratraqueales superiores e inferiores derechos, prevasculares, subcarinales, paracardíacos e hiliares derechos de hasta 16 mm en el eje menor. También se observa linfonodos axilares bilaterales de hasta 34 mm a izquierda. Derrame pleural leve a derecha y laminar a izquierda. Vía aérea principal permeable. Atelectasias subsegmentarias en lóbulo superior derecho, lóbulo medio y lóbulos inferiores y atelectasia parcial del lóbulo inferior derecho. Pequeño quiste pulmonar en el lóbulo superior derecho, inespecífico Esqueleto torácico sin lesiones destructivas. Linfonodos retroperitoneales levemente aumentados de tamaño.

Impresión:
Sin evidencias de tromboembolismo pulmonar. Adenopatías mediastínicas bilaterales, hiliares derechas y axilares bilaterales. Derrame pleural bilateral mayor a derecha. Atelectasias bilaterales.